Tomografía computada de tórax

Hallazgos:
Examen con artefacto de movimiento, lo que disminuye la sensibilidad del examen. Adecuada opacificación de la arteria pulmonar y ramas segmentarias. No se observan defectos de llene en el árbol arterial pulmonar compatibles con trombos. Tronco de la arteria pulmonar de 25 mm de diámetro. Corazón aumentado de tamaño en forma global. Elongación y dilatación aneurismática de la aorta torácica, con diámetro de la aorta ascendente de aproximadamente 54 mm y de la aorta descendente de 46 mm, esta última medida a nivel de T4. Se observa también elongación y dilatación de los segmentos proximales de los vasos supra aórticos. Escasas placas de ateroma marginales calcificadas en cayado aórtico y segmento proximal subclavia derecha. No se observan linfonodos mediastínicos aumentados de tamaño. Linfonodo prominente retropectoral izquierdo, de morfología algo redondeada de 8.5 mm. Superficies pleurales y pericardio sin alteraciones. Árbol traqueo-bronquial principal permeable. Nódulo sólido de 8 mm en el segmento apico posterior. Esqueleto torácico sin lesiones traumáticas ni infiltrativas evidentes.

Impresión:
Examen sin evidencias de tromboembolismo pulmonar. Dilatación aneurismática y elongación de aorta torácica en sus segmentos ascendente y descendente y de segmentos proximales de vasos supraaórticos. Cardiomegalia. Nódulo pulmonar izquierdo, se sugiere control en 6 meses.